Informe de TC de tórax
Hallazgos: Árbol tráqueo-bronquial principal permeable. Grandes vasos mediastínicos de trayecto y calibre normal. Extenso aumento de la atenuación del parénquima pulmonar con patrón en vidrio esmerilado y de relleno alveolar bilateral difuso. En el plano axial es de predominio central y en el eje cráneo-caudal se localiza preferentemente en tercio medio y lóbulos inferiores de ambos pulmones. No se observa derrame pleural. Corazón de tamaño normal. No se observan linfonodos mayores de 10 mm
Impresión: Los hallazgos descritos son compatibles con compromiso infeccioso bilateral difuso, considerar neumonia por germen oportunista (Pneumocistis Jiroveci)